TC de tórax

Descripción de hallazgos:
Árbol traqueo-bronquial principal permeable. Extensa masa de 11,4 x 5,4 x 14,3 cm en el aspecto posterior del hemitórax derecho, con áreas hipodensas sugerentes de necrosis y otras áreas que presentan realce tras la administración de medio de contraste. La lesión contacta la pared torácica posterior, sin producir invasión ni erosión de las costillas y vértebras ni sobrepasar el plano de los músculos intercostales. Presenta contorno lobulado en su aspecto anterior. Se observan adenopatías con áreas necróticas a nivel hiliar, paratraqueal y subcarinal derecho, que alcanzan un tamaño de hasta 40 mm. Existen también adenopatías cervical inferior derecha y mediastínica superior izquierda de menor tamaño. Enfisema paraseptal en lóbulos superiores. Dos nódulos pulmonares subpleurales poligonales de 6 mm en el segmento basal anterior del LID y basal lateral del LII y otros nódulos pulmonares de 6 mm en el segmento posterior del LSD y segmento basal anterior del LID. No se observa derrame pleural. Corazón de tamaño normal. No se observa derrame pericárdico. Grandes vasos mediastínicos de trayecto y calibre normales. Esqueleto torácico sin alteraciones significativas.

Impresión:
Extensa masa de aspecto neoplásico del pulmón derecho, asociada a adenopatías hiliares y mediastínicas. Se sugiere realizar estudio histológico. Nódulos pulmonares bilaterales. Enfisema paraseptal.